HALLAZGOS: Árbol traqueo bronquial principal permeable. La relación del parénquima pulmonar limitada por artefacto de movimiento respiratorio, en estas condiciones no identifico masas, nódulos ni áreas ni condensación, atelectasia pasiva de segmentos basales de ambos lóbulo inferiores. No observo neumotórax. Aorta torácica elongada, tortuosa y con extensas calcificaciones también presentes en tronco supra aórticos. Arteria pulmonar de calibre normal permeable. Corazón aumento de tamaño, destacando un aumento de la aurícula izquierda. Derrame pleural bilateral de leve cuantía mayor a izquierda.
IMPRESIÓN: Derrame bilateral mayor a izquierda, sin realce de las hojas pleurales, cardiomegalia, crecimiento de la aurícula izquierda. Ateromatosis aorto coronaria.